TC de tórax

Hallazgos:
Árbol tráqueo-bronquial principal de calibre normal y permeable. Condensación atelectásica que compromete casi la totalidad del pulmón derecho. Nódulo sólido de 4mm en el LSD. Nódulo sólido de 5mm y otro de 3mm en el segmento apicoposterior del LSI. Nódulo de 4mm y otro de 3mm en la língula. Nódulo de 9mm en el segmento basal lateral del LII. Extenso derrame pleural derecho, que produce desviación de estructuras mediastínicas hacia contralateral. No hay neumotórax. Aorta torácica, troncos arteriales supra aórticos y arteria pulmonar de calibre normales y permeables. Corazón de tamaño normal, sin derrame pericardico. No se observa linfonodos mediastínicos mayores a 10 mm. Adenopatia preaórtica de 12mm.

Impresión diagnóstica:
Extenso derrame pleural izquierdo. Nódulos pulmonares bilaterales, que podrían corresponder a implantes secundarios. Adenopatia preaórtica de naturaleza indeterminada.